TC DE TÓRAX
Antecedentes clínicos de Ca de colon en control. Se dispone de tomografía computada del 11 noviembre del 2017 para comparar. Hallazgos. Tráquea y bronquios de calibre normal, permeables. Persiste nódulo peribronquiolar de 3 mm (imagen 86) en el segmento apical del lóbulo superior derecho sin cambios. No se han agregado nuevas lesiones nodulares pulmonares ni áreas de condensación. Atelectasias subsegmentarias en lóbulo medio y língula. Quiste pulmonar aislado lóbulo superior derecho. No se ha agregado derrame pleural. Corazón con leve dilatación de cavidades derechas, sin cambios. Arteria pulmonar de calibre normal. Raíz aórtica impresionaran dilatada en estudio no gatillado, sin cambios. Aorta ascendente y cayado de calibre conservado. Persiste dilatación del istmo aórtico, de 40 mm. Dispositivo de cierre del ducto arterioso. Tronco vasculares supraaórticos sin variación. No se identifican adenopatías mediastino. No hay evidencias de lesiones óseas.
IMPRESIÓN DIAGNÓSTICA: Pequeño nódulo pulmonar en el lóbulo superior derecho, estable. Examen sin variaciones significativas respecto del control previo.